Tomografía computada de tórax
Hallazgos: Árbol traqueo-bronquial principal permeable. Engrosamiento difuso bronquial, mayor en la regiones medias e inferiores asociado a bronquiectasias cilíndricas, bilaterales. Escasas imágenes de ocupación bronquial por secreciones. Opacidad en vidrio esmerilado en relación a cisuras mayores y región posterior (subpleural) de ambos LI, asociándose en éstos últimos a tenues opacidades reticulares. No se observa imágenes de condensación. Se observa nódulos sólidos subpleurales de 5 mm (imagen 118) en segmento superior de LID y 3 mm (imagen 69) en segmento ápico-posterior de LSI. Superficies pleurales y pericardio sin alteraciones. Corazón de tamaño aumentado. Grandes vasos mediastínicos de trayecto y calibre normal. Ateromatosis cálcica de cayado aórtico, aorta descendente en su porción torácica y coronaria. Linfonodo paracardíaco izquierdo, de 7 mm. No se observan linfonodos mediastínicos aumentados de tamaño. Cambios degenerativos de columna dorsal. Esqueleto torácico sin lesiones traumáticas ni infiltrativas. Tiroides de estructura heterogénea.
Impresión: Engrosamiento bronquial moderado y bronquiectasias cilíndricas bilaterales. Ateromatosis cálcica aorto-coronaria Nódulos tiroideos